TOMOGRAFÍA COMPUTADA DE TÓRAX
DESCRIPCIÓN DE HALLAZGOS: Traqueostomía bien situada, con tubo endotraqueal con extremo a aproximadamente 38 mm de la carina. Traquea y bronquios principales permeables, con algunas secreciones en el lumen de tráquea y bronquio fuente derecho. Imágenes de relleno alveolar en segmentos superior y basal anterior del lóbulo inferior derecho, en lóbulo superior y segmento superior del lóbulo inferior a izquierda, de significativo menor tamaño que en exámenes previos. Leve neumotórax bilateral, con marcada reexpansión de ambos campos pulmonares. Cambios post pleurodesis bilaterales. Dos tubos pleurales a derecha, con extremos hacia el vértice y uno a izquierda con extremo en el ápice del espacio pleural. Estructuras del mediastino sin variaciones significativas. Sonda enteral con extremo infradiafragmático.
IMPRESIÓN: Leve neumotórax bilateral de significativa menor cuantía que en exámenes previos y cambios post pleurodesis bilaterales. Focos de condensación bilaterales de menor tamaño que en exámenes previos. Resto del estudio sin variaciones significativas.